TC DE TÓRAX

HALLAZGOS:
Tráquea y bronquios principales de calibre normal, sin evidencia de estenosis. Mínimas secreciones en bronquio fuente izquierdo. Persiste masa en língula superior que mide aproximadamente 30 mm y que no ha variado significativamente de tamaño respecto del control previo. En control actual persisten algunas áreas de menor densidad central sugerentes de necrosis y se ha agregado broncograma aéreo, este último hallazgo a considerar en contexto post procedimiento. Leve engrosamiento pleural en relación al trayecto de la biopsia percutánea, posiblemente cicatricial. No se han aparecido nuevas lesiones nodulares pulmonares. Se han agregado algunas atelectasias subsegmentaria en língula y en lóbulo inferior izquierdo, y leve derrame pleural izquierdo. No se observa derrame pleural derecho. Mínima cantidad líquido pericárdico. Corazón de tamaño normal. Grandes vasos mediastínicos de calibre y trayecto normales. Catéter venoso derecho con extremo distal en vena cava superior. No se observan adenopatías mediastínicas. Persiste linfonodo paraesofágico de 5 mm. sin cambios. No se identifican lesiones óseas destructivas. Solución de continuidad cutánea de la pared anterior del tórax.

IMPRESIÓN:
Nódulo pulmonar lingular que no ha variado significativamente de tamaño respecto del control previo, agregando broncograma aéreo, hallazgo a considerar en contexto post procedimiento. Leve derrame pleural izquierdo y mínimo derrame pericárdico. Atelectasias subsegmentaria en língula y lóbulo inferior ipsilateral. Solución de continuidad cutánea de la pared anterior del tórax. Resto del estudio sin cambios significativos.